Tomografía computada de tórax

Hallazgos:
Tráquea y árbol bronquial principal permeables y de calibre normales. En el vértice pulmonar izquierdo existe una banda parenquimatosa y corchetes metálicos. No se identifican nódulos ni imágenes de condensación. No se observan bulas residuales ni neumotórax o derrame pleural. Aorta torácica, arteria pulmonar y troncos arteriales supraaórticos permeables y de calibre normales. Cavidades cardíacas de tamaño normal, no se identifica derrame pericárdico. Estructuras mediastínicas de configuración normal.

Impresión diagnóstica:
Cambios postquirúrgicos en vértice pulmonar izquierdo. No se observan bulas residuales.